TC de tórax

Descripción de hallazgos:
Vía aérea principal permeable. No se observa imágenes de condensación. Nódulo en vidrio esmerilado en el segmento apico posterior del lóbulo superior izquierdo, que no ha variado significativamente de tamaño respecto a examen previo. Nódulo de 3 mm en el segmento medial del lóbulo medio, estable. No se observa derrame pleural ni neumotórax. Grandes vasos mediastínicos de trayecto y calibre normales. Corazón de tamaño normal. No se observa linfonodos mediastínicos mayores de 10 mm.

Impresión diagnóstica:
Nódulos pulmonares bilaterales, estable en tamaño.